TC de tórax

Hallazgos:
Examen técnicamente adecuado, con buena opacificación de la arteria pulmonar y sus ramas. No se observan defectos de llene en el árbol pulmonar compatibles con trombo. El tronco de la arteria pulmonar mide 26 mm. Cámaras cardíacas de tamaño conservado, con relación VD-VI menor a uno. Grandes vasos mediastínicos sin alteraciones. La aorta ascendente mide 32 mm, la aorta descendente 23 mm. Tenues calcificaciones parietales del arco aórtico y la aorta ascendente. Leve derrame pleural bilateral asociado a condensaciones de aspecto atelectásico bilateral. Leve derrame pericárdico. Arbol traqueobronquial principal permeable. Enfisema centrolobulillar. Tenues opacidades periféricas en vidrio esmerilado en la base pulmonar derecha. No se observan nódulos pulmonares mayores a 4 mm. Esqueleto torácico sin alteraciones significativas.

Impresión diagnóstica:
Examen sin evidencias de tromboembolismo pulmonar. Derrame pleural bilateral asociado a condensaciones de aspecto atelectásico. Leve derrame pericárdico.